Informe de TC de tórax

Descripción de hallazgos:
Vía aérea principal permeable. Impactación mucosa en bronquio segmentario basal derecho. Nódulo calcificado en el segmento basal lateral del lóbulo inferior derecho, benigno. Nódulo subpleural de 6 mm en el segmento lateral del lóbulo medio (imagen 260). No se observa focos de condensación. Retículo subpleural bilateral, de predominio en los segmentos posteriores, asociado a tenue vidrio esmerilado y bronquiolectasias por tracción, con leve gradiente craneocaudal. No se observa panal. Superficies pleurales y pericardio sin alteraciones. Grandes vasos mediastínicos de calibre normal. Como variante anatómica, la arteria vertebral izquierda se origina directamente desde el arco aórtico. Ateromatosis calcificada aortocoronaria. Corazón de tamaño normal. No se observa linfonodos mediastínicos aumentados de tamaño. Esqueleto torácico sin lesiones infiltrativas. Nódulo hipodenso de 4 mm en el lóbulo tiroideo derecho. Pequeñas hernias diafragmáticas posteriores bilaterales con contenido adiposo. Masa renal derecha, concordante con diagnóstico de referencia. Nódulos hipodensos en el lóbulo hepático izquierdo riñón izquierdo de aspecto quístico.

Impresión:
Enfermedad pulmonar difusa con fibrosis, que puede corresponder a UIP o a NSIP fibrosante. Nódulo pulmonar del LM de naturaleza indeterminada. Ateromatosis aortocoronaria.